Informe de TC de tórax
Hallazgos: Árbol traqueo-bronquial principal permeable. No se observan imágenes de condensación. Numerosos nódulos pulmonares sólidos bilaterales, la mayoría menores de 5 mm, con algunos nódulos nuevos. También se observa aumento del tamaño algunos nódulos, a modo de ejemplo, un nódulo en el segmento superior de la língula, mide 5 mm (imagen 159) y anteriormente medía 3 mm. Algunas de nódulo descrito presenta cavitación central. La opacidad nodular triangular descrita en el segmento basal lateral del lóbulo inferior derecho impresiona sin cambios. Superficies pleurales y pericardio sin alteraciones. Grandes vasos mediastínicos de calibre trayecto normales. No se observan linfonodos mediastínicos ni hiliares aumentadas tamaño. No se observan lesiones óseas traumáticas ni destructivas. Reservorio de quimioterapia en región pectoral derecha, con extremo distal del catéter en vena cava superior.
Impresión diagnóstica: Numerosos nódulos pulmonares, respecto a estudio previo hay algunos nuevos y algunos han aumentado de tamaño.